TOMOGRAFÍA COMPUTADA DE TÓRAX
HALLAZGOS: Artefacto de movimiento respiratorio que degrada la calidad de la imagen. Tráquea y bronquios principales permeables y de calibre conservado. Condensación de los segmentos basales del LID . Pequeña opacidad de relleno alveolar periférica en LII. Engrosamiento del intersticio axial bilateral. Derrame pleural bilateral leve mayor a derecha. No se observan nódulos pulmonares sospechosos. Arteria pulmonar principal aumentada de tamaño , midiendo 32 mm de diámetro. Resto de grandes vasos de configuración y calibre conservado. Ateromatosis aórtica. Corazón de tamaño conservado Moderado derrame pericárdico. Linfonodos mediastínicos paratraqueales derechos de hasta 11 mm de diámetro. Calcificación disco intervertebral a nivel dorsal medio.
IMPRESIÓN: Condensación basal del LID y foco de relleno alveolar del LII. Derrame pleural leve bilateral mayor a derecha. Algunos signos de edema pulmonar intersticial. Derrame pericárdico moderado Aumento del diámetro del tronco de la arteria pulmonar. Ateromatosis aórtica.